TOMOGRAFÍA COMPUTADA DE TÓRAX

DESCRIPCIÓN DE HALLAZGOS:
Tráquea y bronquios principales permeables y de calibre normal. En el parénquima pulmonar no se observan nódulos ni signos de compromiso intersticial. Superficies pleurales normales. Grandes vasos de configuración y calibre conservado. Corazón de tamaño normal. No se observan linfonodos hiliares o mediastínicos aumentados de tamaño. Estructura ósea sin lesiones.

IMPRESIÓN:
Examen sin hallazgos de diseminación secundaria intratorácica.